Informe de TC de tórax

Hallazgos:
Vía aérea central permeable. Algunos tapones mucosos en la vía aérea distal. Persisten múltiples nódulos pulmonares bilaterales de hasta 9 mm que comprometen los distintos segmentos pulmonares, de predominio en los lóbulos superiores, no han variado significativo respecto del control tomográfico previo. Persisten bronquiectasias cilíndricas y varicosas que comprometen el segmento anterior del lóbulo superior derecho, con atelectasia de dicho segmento, con disminución del relleno alveolar asociado. Bandas atelectásicas en el lóbulo inferior derecho, de menor cuantía respecto del control previo. Persisten sin cambios pequeñas áreas de condensación periféricas en los lóbulos superiores. Cavidades pleurales libres. Corazón de tamaño normal Arteria pulmonar de calibre conservado. Aorta de calibre y trayecto normales. No se identifica adenopatías mediastínicas ni axilares. Glándula tiroides con nódulo calcificado lóbulo derecho sin variación. Lesión de estirpe lipomatosa en el espesor muscular redondo menor derecho, sin cambios. Secuelas de fracturas costales derechas. Catéter yugular derecho con un loop distal y extremo en vena yugular derecha.

Impresión diagnóstica:
Disminución de tamaño del foco de condensación y atelectasia del lóbulo superior derecho. Resolución de la atelectasia del lóbulo inferior derecho. Resto del estudio sin cambios significativos.